Informe de TC de tórax

Hallazgos:
Tráquea y vía aérea principal permeable, de calibre normal. No se observan focos de condensación pulmonar. No hay signos de derrame pleural o neumotórax. Pequeños granulomas calcificados. Nódulo de 2 mm en el segmento apicoposterior del LSI. Nódulo de 3 mm en el segmento lateral del LII. Enfisema centrolobulillar mayor en los lóbulos superiores. Corazón de tamaño normal. La aorta ascendente mide 35 mm y la descendente 25 mm. Arteria pulmonar principal de 23 mm. Esófago dilatado, con contenido líquido y gaseoso, probablemente secundario a distensión gástrica. Placas ateromatosas calcificadas parietales del arco aórtico y arterias coronarias No se observan adenopatías mediastínicas ni hiliares.

Impresión:
Pequeños nódulos pulmonares de naturaleza indeterminada. Enfisema centrolobulillar leve. Aterosclerosis aórtica y coronaria.